Hallazgos: Árbol tráqueo-bronquial principal permeable. Grandes vasos mediastínicos de trayecto y calibre normal. Pulmones bien insuflados, sin sombras de condensación. Pequeña imagen quistica de 6 mm de diámetro en el segmento posterior del lobulo superior derecho, sin cambios respecto a examen previo. Nódulo de 4 mm de diámetro en el segmento basal anterior del lobulo inferior derecho, sin cambios. No se observa derrame pleural. No se observa linfonodos mediastínicos aumentados de tamaño. Corazón de tamaño normal.
Impresión diagnóstica: Nódulo pulmonar de aspecto indeterminado e imagen quística pulmonar, sin cambios respecto a examen previo.